Tomografía computada de tórax

Hallazgos:
Artefacto de movimiento. Buena opacificación de la arteria pulmonar y sus ramas. No se observan defectos de llene endovasculares en el árbol arterial pulmonar compatibles con trombos. Tronco de la arteria pulmonar de 29 mm de diámetro. Corazón de tamaño normal. Relación VD/VI < 1. Pericardio sin alteraciones. Elongación de los troncos supraaórticos. Aorta con calcificaciones en su pared. No se observan linfonodos mediastínicos aumentados de tamaño. Árbol traqueo-bronquial principal permeable. Pulmones sin imágenes de condensación ni nódulos sospechosos, con bandas atelectásicas subsegmentarias basales bilaterales. Leve derrame pleural bilateral. Numerosas lesiones osteolíticas en esqueleto torácico y fracturas, algunas asociadas a masas de partes blandas, sin cambios significativos, concordantes con diagnóstico de referencia. Pequeño nódulo hipodenso tiroideo derecho de 5 mm.

Impresión diagnóstica:
Examen sin evidencias de tromboembolismo pulmonar. Derrame pleural bilateral leve. Ateromatosis cálcica aórtica.